TC DE TÓRAX

DESCRIPCIÓN DE HALLAZGOS:
Árbol traqueobronquial principal permeable. Pulmones adecuadamente insuflados. En el vértice pulmonar izquierdo persiste un nódulo de 4 mm sin cambios (imagen 26). Persisten también las opacidades lineales subpleurales de ambos vértices pulmonares. Focos mal delimitados en vidrio esmerilado del segmento anterior de lóbulo superior derecho, lateral del lóbulo medio y basal posterior del lóbulo inferior derecho sin cambios. No observo opacidades pulmonares nuevas. Adenopatía en hilio pulmonar derecho, de 10 mm, sin cambios. Adenopatía cervical inferior izquierda de 8 mm sin cambios. Corazón y vasos mediastino de calibre y trayecto conservados, no observo derrame pleural ni pericárdico. En cuanto a la estructura ósea está no muestra evidencias de lesiones.

IMPRESIÓN:
Control que no muestra cambios significativos en la opacidades pulmonares así como tampoco los linfonodos aumentados de tamaño en hilio derecho y cervical inferior izquierdo.